Informe de TC de tórax
Hallazgos: El nódulo de 4 mm del lóbulo inferior izquierdo no presenta cambios. No se observan otros nódulos. Superficies pleurales normales, sin derrame. Corazón y grandes vasos sin cambios. Linfonodos hiliares y mediastínicos normales. Lesión lítica en la cuarta costilla derecha con menor aumento de partes blandas adyacentes. Fractura de la sexta costilla derecha levemente desplazada que no estaba presente en el estudio anterior. Imagen lítica de noveno cuerpo vertebral dorsal y de L1.
Impresión: Nódulos pulmonares y lesiones líticas óseas sin cambios. Fractura de sexta costilla derecha.